TC de tórax

Descripción de hallazgos:
Vía aérea principal permeable. No se observa focos de condensación ni nódulos pulmonares de carácter sospechoso. Pequeño nódulo calcificado en el lóbulo superior derecho, benigno. No se observa derrame pleural. Grandes vasos mediastínicos permeables y de calibre conservado. En particular, el tronco arteria pulmonar de calibre normal, mide 24 mm. Corazón de tamaño normal, no se observa derrame pericárdico. Glándula tiroides de parénquima heterogéneo, aumentada de tamaño. No se observa adenopatías. Esqueleto torácico sin lesiones de aspecto agresivo. Incurvación escoliótica en S itálica de columna dorsal superior.

Impresión:
Bocio difuso.